TC de tórax
Descripción de hallazgos: Árbol traqueo-bronquial principal permeable. No se observa focos de condensación. Nódulo pulmonar periférico sólido de 4 mm en el segmento apical de lóbulo superior derecho (imagen 74). Superficies pleurales y pericardio sin alteraciones. Corazón de tamaño normal. Calcificación de arterias coronarias. Grandes vasos mediastínicos de trayecto y calibre normales. No se observa linfonodos mediastínicos aumentados de tamaño. Masa axilar izquierda, de densidad de partes blandas de 60 x 52 mm, de contornos lobulados, con aumento de la densidad del tejido adiposo adyacente, asociada a adenopatías axilares y retropectorales ipsilaterales de hasta 16 mm. Esqueleto torácico sin lesiones traumáticas ni destructivas.
Impresión: Masa axilar izquierda asociada a adenopatías regionales, que plantean como posibilidad diagnóstica un síndrome linfoproliferativo. Pequeño nódulo pulmonar del lóbulo superior derecho de naturaleza indeterminada. Ateromatosis coronaria.